Descripción de hallazgos:
Se logra adecuado contraste a nivel de arteria pulmonar y ramas segmentarias. No se observan defectos de llene sugerentes de trombos. Arteria pulmonar a nivel de la bifurcación de calibre normal. Cámaras cardiacas de tamaño normal, sin desviación de septo y con relación VD/VI menor a 1. Árbol tráqueo-bronquial principal permeable. Grandes vasos mediastínicos de trayecto y calibre normal. Como variante se observa origen común del tronco arterial braquiocefálico derecho y de la carótida común izquierda. Pulmones sin imágenes de condensación. Pequeño nódulo calcificado de 3mm en lóbulo superior derecho. Atelectasias subsegmentarias en el segmento superior y basal posterior del lóbulos inferior izquierdo. No se observa derrame pleural. Adenopatías pretraqueales y paraesofágicas de hasta 11mm. En cortes abdominales se observan quistes hepático de 15mm en el segmento VII y de 9mm en el segmento V. Quistes renales bilaterales de hasta 26mm

Impresión:
Examen negativo para tromboembolismo pulmonar. Atelectasias subsegmentarias en lóbulo inferior izquierdo. Adenopatías mediastínicas pretraqueales y paraesofágicas. En cortes abdominales se observan quistes hepáticos y renales bilaterales de aspecto simple.